TC DE TÓRAX
HALLAZGOS: Tráquea y bronquios permeables. Leve a moderado derrame pleural derecho. Disminución de volumen del lóbulo inferior derecho. En la región periférica y contactando con la superficie pleural se observa una lesión nodular de 6 x 3 cm. de diámetro que se asocia a incurvación de las estructuras bronco-vasculares. Con uso de contraste endovenoso se visualizan las estructuras vasculares en su interior y no se observan áreas hipodensas que sugieran reemplazo del parénquima a este nivel. En el lóbulo medio también se observa una lesión periférica, de morfología triangular con incurvación de las estructuras bronco-vasculares y disminución de volumen. En el resto del parénquima destaca leve enfisema de predominio centro lobulillar. No se observan otras imágenes nodulares mayores de 3 mm. Grandes vasos mediastínicos de trayecto y calibre conservado. Arterio-esclerosis aórtica. Corazón de tamaño normal. Leve cantidad de líquido pericárdico. Linfonodos hilares y mediastínicos de tamaño normal. Hernia hiatal por deslizamiento. No se observan lesiones óseas destructivas. Cambios degenerativos en la región cervical inferior.
IMPRESIÓN DIAGNÓSTICA: Derrame pleural derecho leve a moderado. Imágenes de aspecto nodular en la base del hemitórax derecho que con mayor probabilidad corresponden a atelectasia redonda. Enfisema pulmonar. Hernia hiatal por deslizamiento.